Hallazgos:
Árbol traqueo-bronquial principal permeable. Pulmones adecuadamente insuflados, sin imágenes de condensación. Enfisema paraseptal de predominio en ápices pulmonares, de leve mayor cuantía que en examen previo. Bandas atelectásicas que revierten parcialmente en prono. Nódulo calcificado de 4 mm en segmento basal lateral del LII. Superficies pleurales y pericardio sin alteraciones. Corazón de tamaño normal. Clips quirúrgicos y material de sutura en mediastino. Grandes vasos mediastínicos de trayecto y calibre normales. Ateromatosis cálcica aórtica. No se observan linfonodos mediastínicos aumentados de tamaño. Esqueleto torácico sin lesiones.

Impresión:
Enfisema paraseptal de predominio en apices. Atelectasias basales izquierdas. Ateromatosis cálcica aórtica.